Descripción de hallazgos:
Tubo traqueal a 28 mm de la carina. Vía aérea central principal permeable. Pulmones hipoinsuflados con múltiples focos de condensación bilaterales, imágenes de relleno alveolar y engrosamiento septal bilateral con mayor compromiso del campo pulmonar derecho. Corazón de tamaño normal. Grandes vasos del mediastino de calibre conservado. No se observa derrame pleural ni pericárdico. Numerosas adenopatías prevasculares, paratraqueales superiores e inferiores y subcarinales de hasta 16mm. Esqueleto torácico sin lesiones agresivas. Sonda enteral avanzada infradiafragmàtica.

Impresión diagnóstica:
Múltiples focos de condensación bilaterales de aspecto infeccioso inflamatorio. Adenopatías mediastínicas.